Tomografía computada de tórax

Descripción de hallazgos:
Árbol traqueo-bronquial principal permeable Nódulos pulmonares bilaterales, algunos de ellos sólidos, otros en vidrio esmerilado, de contornos parcialmente definidos, el mayor de ellos mide 27 mm, localizado en el segmento lingular inferior del LSI. La distribución es peribronquial y perférica. Nódulos calcificados apicales bilaterales, de aspecto benigno. Opacidades reticulares bibasales periféricas, asociadas a bronquiectasias por tracción y panal, mayor a derecha. Focos de enfisema paraseptal y quistes pulmonares bilaterales. Corazón de tamaño normal. No se observa derrame pericárdico. Grandes vasos mediastínicos de trayecto y calibre normales. Calcificaciones parietales de aorta y sus ramas supraórticas y coronarias. No se observa derrame pleural. Linfonodo calcificado paratraqueal superior derecho. Linfonodos subcarinales y paratraqueales inferiores izquierdo aumentados de tamaño hasta 14 mm. en el eje menor. Gran masa de partes blandas cervical inferior izquierda de 40 x 48 mm., la que realza tenuemente tras la administración de contraste. Esta masa desplaza los vasos y presenta un delgado plano graso de clivaje con el lóbulo tiroideo ipsilateral, el cual se encuentra desplazado en dirección anteromedial Lesiones óseas destructivas, más evidentes en el aspecto anterior de la 2ª y 4ª costillas izquierdas, asociadas a masas redondeadas de partes blandas captantes de contraste.

Impresión diagnóstica:
Metástasis óseas. Masa cervical inferior izquierda de aspecto neoplásico que se sugiere estudiar en forma dirigida. Nodulos pulmonares bilaterales que pueden corresponder a implantes secundarios. Adenopatias mediastinicas. Enfermedad pulmonar intersticial con elementos de fibrosis. Enfisema paraseptal y quistes pulmonares bilaterales.